Informe de TC de tórax
Antecedentes clínicos: Neoplasia de ovario.
Hallazgos: Tráquea y bronquios permeables. Se observa una variante de la segmentación pulmonar derecha con ausencia lóbulo medio. No se observan focos de condensación o nódulos sospechosos. No se observa derrame o engrosamiento pleural. Aorta torácica y arteria pulmonar de calibre conservado. Corazón de tamaño normal. No se observan adenopatías hiliares o mediastínicas. Linfonodos cervicales inferiores y axilares normales. Estructura ósea sin lesiones destructivas o infiltrativas. Acuñamiento del cuerpo vertebral de T6.
Impresión: Examen sin hallazgos sugerentes de diseminación en el tórax.